TC DE TÓRAX
HALLAZGOS: Árbol traqueo-bronquial principal permeable. Pulmones hiponsuflados. Condensación atelectásica del segmento posterior del lóbulo superior derecho y de los segmentos basales mediales y posteriores de ambos lóbulos inferiores Atelectasias pasivas bibasales. Leve derrame pleural bialteral. Sin engrosamientos ni calcificaciones a nivel pericardico. Corazón de tamaño normal. Grandes vasos mediastínicos de trayecto y calibre normales. Adenopatía hiliar derecha de 10,1mm. Esqueleto torácico sin lesiones traumáticas ni infiltrativas.
IMPRESIÓN: Atelectasia de los segmentos basales mediales y posteriores de ambos lóbulos inferiores Adenopatía hiliar derecha.